Tomografía computada de tórax
Hallazgos: Tráquea y bronquios principales permeables. Traqueostomía bien posicionada. No se observan focos de condensación ni nódulos sospechosos. Atelectasias subsegmentarias en lóbulos inferiores. Leve derrame pleural bilateral. Defectos de llene central en segmento posterior de lóbulo superior derecho, rama interlobar y segmentaria para el lóbulo inferior derecho, compatible con trombos. Defectos de llene centrales en venas yugulares internas, compatibles con trombos. Tronco de la arteria pulmonar mide 33 mm. Cámaras cardíacas de tamaño conservado, con relación VD/ VI menor a 1. Ateromatosis cálcica arterias coronarias. No se observa adenopatías mediastínicas. Pequeña hernia hiatal por deslizamiento. Sonda enteral avanzada en estómago. Esqueleto torácico sin lesiones destructivas. Tiroides aumentada de tamaño con masa inferior izquierda, heterogénea con áreas quísticas y calcificación periférica de 33 mm, sin cambios. Catéter venoso subclavio derecho con extremo distal en vena cava superior. En la región axilar profunda derecha se ve imagen bien delimitada de 4 cm con densidad partes blandas no evidente estudio previo, compatible con hematoma.
Impresión: Tiroides aumentada de tamaño con masa inferior izquierda. Tromboembolismo pulmonar de la rama interlobar y segmentario derecho. Trombosis venosa yugular bilateral. Leve derrame pleural bilateral. Ateromatosis aortocoronaria.